Tomografía computada de tórax
Descripción de hallazgos: Aorta torácica de calibre y trayecto conservados en todos sus segmentos. Prótesis aórtica con extremo proximal situado a nivel del origen de la subclavia izquierda y distal a nivel de T7. No se identifica signos de hematoma intramural ni flaps de disección en aorta torácica. Tampoco se observan leaks en relación a la prótesis. Troncos supraaórticos permeables, sin signos de estenosis, trombosis ni flaps de disección. Tronco de la arteria pulmonar de 22 mm de diámetro. Corazón de tamaño normal. Pericardio sin alteraciones. Linfonodos mediastínicos de tamaño normal. No se observa derrame pleural . Árbol traqueo-bronquial principal permeable. Pulmones adecuadamente insuflados, sin imágenes de condensación ni nódulos. Fracturas recientes del aspecto anterolateral de los arcos costales derechos 6 y 7, sin desplazamiento significativo.
Impresión: Prótesis de aorta descendente sin signos de complicación. Fracturas costales derechas.